Tomografía computada de tórax
Hallazgos: Artefacto de movimiento de predominio en tórax superior lo que degrada la calidad de la imagen. Árbol traqueobronquial principal permeable. Disminución de volumen del pulmón izquierdo asociado a atelectasias y escaso relleno alveolar. Engrosamiento de septos interlobulillares y moderado engrosamiento bronquial. Derrame pleural bilateral moderado, con cambios secundarios a pleurodesis en el lado izquierdo. Atelectasia en el LII asociado al derrame. Escaso neumotórax izquierdo. Corazón de tamaño normal. Leve derrame pericárdico. Grandes vasos mediastínicos de calibre y trayecto conservados. Catéteres venosos con extremo distal en vena cava superior. Adenopatías paraaórticas y subaórticas de hasta 15 mm, paratraqueales inferiores derechas de hasta 16 mm y paraesofágicas de hasta 16 mm, todas de mayor tamaño respecto a examen previo. Aumento de densidad lineal de partes blandas en hemitórax izquierdo posiblemente en relación a sitio de punción de pigtail previo. Foco de enostosis en cuerpo vertebral de T12. Cambios degenerativos en columna dorsal. Nódulo tiroideo izquierdo.
Impresión diagnóstica: Moderado derrame pleural bilateral. Cambios secundarios a pleurodesis izquierda. Engrosamiento intersticial pulmonar izquierdo que puede estar dado por infiltración linfomatosa o por edema. Adenopatías mediastínicas.